INFORME DE TC DE TÓRAX
HALLAZGOS: Tráquea y bronquios principales permeables, de calibre conservado. Densidades lineales subpleurales y opacidades en vidrio esmerilado en la periferia de los segmentos basales, en forma bilateral, que no se modifican en prono. No se observan focos de condensación ni nódulos. Grandes vasos mediastínicos de calibre conservado. La arteria pulmonar mide 25 mm, la aorta ascendente 29 mm y la descendente 23 mm. Calcificaciones parietales aórticas y de arterias coronarias. No se observan linfonodos mediastínicos, hiliares ni parietales aumentados de tamaño. Corazón de tamaño normal. Pleura y pericardio sin alteraciones.
IMPRESIÓN: Las áreas de vidrio esmerilado descritas en lóbulos inferiores son inespecíficas. De acuerdo con antecedentes clínicos pudieran corresponder a manifestación de toxicidad a drogas Ateromatosis aórtica y coronaria.